Tomografía computada de tórax
Descripción de hallazgos: Se logra adecuada opacificación de arterias pulmonares y sus ramas. No se observa imágenes intraluminales sugerentes de trombos. Arteria pulmonar de calibre normal, mide 2,5 cm de diámetro. Aorta de trayecto y calibre normales Relacion VD/VI menor a 1. Corazon levemente aumentado de tamaño. Se observa algunos linfonodos mediastinicos calcificados. Pequenas linfoadenopatias hiliares derechas. Tráquea y bronquios principales permeables. Banda atelectásica en lóbulo superior derecho y segmento inferior de la língula. No se observa focos de condensación, tampoco imágenes sugerentes de fibrosis pulmonar. Se observa algunas imágenes densas basales derechas de aspecto hipoventilatorio. Sin signos de derrame pleural no neumotórax.
Impresión: Examen sin signos actuales de TEP.